Informe de TC de tórax
Descripción de hallazgos: Examen técnicamente adecuado, con buena opacificación de la arteria pulmonar y sus ramas. No se observan defectos de llene en el árbol arterial pulmonar compatibles con trombos. Tronco de la arteria pulmonar de 27 mm de diámetro. Cámaras cardiacas de tamaño conservado, con relación VD/VI < 1. Grandes vasos mediastínicos sin alteraciones. No se observan linfonodos mediastínicos aumentados de tamaño. Superficies pleurales y pericardio sin alteraciones. Árbol traqueo-bronquial principal permeable. Se identifica a atelectasia de lóbulo medio. Múltiples pequeños nódulos centrolobulilalres de distribución peribroncovascular en árbol en brote de forma bilateral mayor a derecha y en el lóbulo medio de probable origen inflamatorio-infeccioso. Esqueleto torácico sin lesiones traumáticas ni infiltrativas evidentes.
Impresión diagnóstica: Examen sin evidencias de tromboembolismo pulmonar. Atelectasia del lóbulo medio. Múltiples nódulos centrolobulillares en árbol en brote bilaterales, de probable origen inflamatorio-infeccioso.